Tomografía computada de tórax
Descripción de hallazgos: No se observa medio de contraste en territorio arterial para los lóbulos medio e inferior derecho ni para segmento ápico posterior del lóbulo superior izquierdo. Se observa un defecto de llene lineal en la arteria para el segmento anterior del lóbulo superior derecho, una obstrucción parcial de su lumen, compatible con un trombos de aspecto crónico. Se observan defectos lineales en la arterias para los segmentos antero medial, lateral y posterior, también compatible con trombos crónico. Tronco de la arteria pulmonar mide 28 mm. Corazón de tamaño conservado. Se observa un engrosamiento de la pared del ventrículo derecho, con una relación de VD/VI > 10 compatible con sobrecarga ventricular derecha. Traquea y bronquios principales permeables, de calibre conservado. Pulmones adecuadamente insuflados, con opacidades lineales bibasales compatible con atelectasia. Linfonodos mediastínicos, hiliares y parietales sin alteraciones. No se observa derrame pleural.
Impresión: Tromboembolismo pulmonar segmentario bilateral, de aspecto crónico, con signos de sobrecarga ventricular derecha, sin cambios significativos al comparar con estudio previo.